Tomografía computada de tórax

Hallazgos:
Cavidades cardíacas morfológica y funcionalmente normosituadas. El ventrículo izquierdo es de calibre y configuración habitual. Ventrículo derecho se observa dilatado, alcanzando un diámetro transverso de 5 cm y longitudinal aproximadamente de 9 cm. La aurícula derecha se ve moderadamente dilatada, mide 5.8 x 5.3 cm. La aurícula izquierda es de calibre normal, alcanza 5 x 3.7 cm. Se confirma la presencia de defecto del tabique interauricular tipo seno venoso ubicado inmediatamente caudal y anterior a la desembocadura de la vena cava superior, el cual mide 1 cm. Se demuestra un segundo defecto del tabique, ubicado adyacente a la desembocadura de las venas pulmonar inferior derecha y cava inferior, el cual mide 15 mm. Las venas pulmonares superiores e inferiores drenan en la aurícula izquierda. Existe una vena cava superior izquierda persistente, que drena el seno coronario, el cual se observa dilatado, alcanzando un diámetro de 3 cm, drena hacia la aurícula derecha, sin observar comunicación entre seno coronario y aurícula izquierda. La arteria pulmonar se ve dilatada, alcanzando un diámetro de 4.2 cm en el tronco. Aorta torácica de calibre normal y configuración habitual. A nivel del parénquima pulmonar cabe consignar la presencia de un patrón habitual de ramificación de los bronquios y dilatación difusa de las ramas intrapulmonares de la arteria pulmonar, las cuales no presentan defectos de llene. Las arterias coronarias presentan origen habitual en la raíz aórtica, son permeables y de buen calibre.

Impresión diagnóstica:
Defecto interauricular complejo compuesto por dos puntos de comunicación, uno tipo seno venoso adyacente a la vena cava superior y la segunda adyacente a la vena pulmonar inferior derecha. Vena cava superior izquierda persistente, drenando en el seno coronario, el cual se observa dilatado. Signos de hipertensión pulmonar y sobrecarga del ventrículo derecho, el cual se observa dilatado en forma severa.